TC de tórax

Hallazgos:
Tráquea y bronquios principales permeables. Pequeño traqueocele posterolateral derecho. Catéter de quimioterapia con su extremo distal en vena cava superior. Variante anatómica en el lóbulo superior derecho (cisura accesoria de la ácigos). No se identifican nódulos pulmonares sospechosos. Superficie pleural lisa. Grandes vasos mediastínicos de trayecto y calibre normales. No se observa linfonodos mediastínicos aumentados de tamaño. Corazón de tamaño normal. Pericardio fino.

Impresión diagnóstica:
Sin evidencia de diseminación intratorácica de su enfermedad de base.